Informe de TC de tórax
Hallazgos: Artefacto por movimiento respiratorio. Vía aérea principal permeable, secreciones en el lumen de la tráquea. Impactaciones mucosas en la vía aérea distal del pulmón derecho. Han aparecido focos de condensación y vidrio esmerilado parcheados peribroncovasculares en el pulmón izquierdo, mayores en el lóbulo superior y otros focos de condensación de similar distribución en lóbulo inferior derecho. Leve disminución de tamaño de la condensación cavitada apical y posterior del lóbulo superior derecho. No se reconoce nódulos mayores de 5 mm. Leve engrosamiento septal liso en el lóbulo superior derecho, puede corresponder a edema. Moderado hidroneumotórax derecho, de menor cuantía que en examen previo, con realce difuso de las hojas pleurales, sin lóculos en este control. Leve derrame pleural izquierdo, no presente en estudio anterior. Corazón y vasos del mediastino sin cambios. No se observaron adenopatías. Sonda enteral avanzada a abdomen. Algunas fracturas costales derechas no desplazadas, con signos de consolidación en evolución. Resto del estudio sin nuevos hallazgos significativos que consignar.
Impresión diagnóstica: Neumonía multifocal, con áreas cavitadas en el lóbulo superior derecho, de leve menor tamaño. Moderado hidroneumotórax derecho, de menor cuantía. Leve derrame pleural izquierdo.